TC DE TÓRAX
HALLAZGOS: Árbol traqueo-bronquial principal izquierdo y remanente derecho permeables. Suturas en muñón del bronquio lobar superior derecho. No se observa imágenes de condensación. Escasas bandas apicales derecha de aspecto cicatricial. Nódulo pulmonar sólido de 3 mm en el segmento basal lateral de lóbulo inferior derecho. Superficies pleurales y pericardio sin alteraciones. No se observa derrame pleural. Corazón y grandes vasos mediastínicos lateralizados a la derecha, y de calibre normal. No se observan linfonodos mediastínicos aumentados de tamaño. Esqueleto torácico sin lesiones traumáticas ni destructivas evidentes.
IMPRESIÓN DIAGNÓSTICA: Cambios post quirúrgicos de bilobectomía derecha. Hiperinsuflación compensatoria lobar inferior derecha Mediastino lateralizado a la derecha de forma secundaria. Diminuto nódulo pulmonar LID de carácter indeterminado.